Tomografía computada de tórax

Descripción de hallazgos:
Tráquea y bronquios fuentes permeables. Tubo endotraqueal con extremo a 46 mm de la carina. Condensación y atelectasia de parte de los lóbulos inferiores. Opacidad nodular subpleural de 7 mm en segmento apical del lóbulo superior derecho. Leve derrame pleural bilateral, mayor a derecha. Aorta torácica permeable y de calibre conservado. Aumento de calibre del tronco de la arteria pulmonar hasta 34 mm. Corazón de tamaño normal. Linfonodos mediastínicos de tamaño normal. Catéter venoso izquierdo con extremo en vena cava superior, donde se observa una imagen hipodensa que impresiona corresponder a artefacto dado por flujo. Sonda enteral con extremo infradiafragmático. Marcados cambios degenerativos en columna dorsal.

Impresión diagnóstica:
Condensación y atelectasia parcial de los lóbulos inferiores. Derrame pleural bilateral. Aumento de calibre del tronco de la arteria pulmonar.